TC DE TÓRAX
DESCRIPCIÓN DE HALLAZGOS: Examen técnicamente adecuado con buena opacificación de la arteria pulmonar y de sus ramas. No se observan defectos de llene en las arterias pulmonares sugerentes de trombos. Cámaras cardíacas de tamaño conservado, con adecuada relación del VD /VI. Tronco la arteria pulmonar levemente dilatada, mide 33 mm. Ha aparecido leve derrame pericárdico. Engrosamientos pleurales nodulares a derecha e izquierda de hasta 11 mm, este último con pequeña calcificación puntiforme. No se observa derrame pleural. Las adenopatías mediastínicas permanecen sin cambios significativos de tamaño Nódulo solido irregular dde la región apical del lóbulo superior izquierdo de 12 mm, persistente. Las opacidades en vidrio esmerilado del lóbulo superior derecho y língula, han aumentado discretamente respecto al estudio previo También han aumentado las pequeñas opacidades nodulares en la língula, algunos pericisurales y pequeños focos vidrio esmerilado en la base del pulmón izquierdo. Opacidad nodular basal izquierda (imagen 289), de morfología aplanada, de aspecto atelectásico. Resto del examen sin cambios significativos.
IMPRESIÓN: Estudio negativo para tromboembolismo pulmonar. Discreto aumento de las opacidades en vidrio esmerilado y nodulares, algunos pericisurales, en campo pulmonar derecho. Nódulo sólido irregular apical izquierdo persistente. Engrosamientos nodulares pleurales bilaterales, indeterminados. Se ha agregado leve derrame pericárdico Adenopatías mediastínicas sin cambios significativos. Dilatación del tronco de la arteria pulmonar.